Tomografía computada de tórax

Hallazgos:
Árbol tráqueo-bronquial principal permeable. Pulmones bien insuflados. En segmento anterior del lobulo superior derecho se observa un grupo de densidades centrolobulillares y una pequeña condensación nodular. Atelectasias subsegmentarias del lóbulo superior izquierdo, medio y de la língula. Grandes vasos mediastínicos de calibre normal. Aorta elongada. No se observa derrame pleural. No se observa linfonodos mediastínicos aumentados de tamaño. Corazón de tamaño normal.

Impresión:
Las alteraciones descritas en el lobulo superior derecho posiblemente corresponden a un cuadro inflamatorio/infeccioso. Se sugiere control precoz.